Tomografía computada de tórax

Hallazgos:
Examen técnicamente adecuado, con opacificación de la arteria pulmonar y sus ramas principales. No se observan defectos de llene compatibles con trombos. Corazón de tamaño normal, con adecuada relación entre ventrículo derecho y ventrículo izquierdo (menor a 1, sin abombamiento del septo interventricular). Grandes vasos mediastínicos de calibre y trayecto normal. La aorta ascendente mide 28 mm y el tronco de la arteria pulmonar 21 mm. No se observan linfonodos mediastínicos aumentados de tamaño. Árbol traqueo bronquial principal permeable. No se observan imágenes de condensación. Opacidad nodular alargada peribroncovascular en el segmento basal lateral del LID, de aproximadamente 17 mm, con discreto realce. Atelectasias subsegmentarias en LM y LID. Superficies pleurales lisas. No se observa derrame. Escaso tejido tímico en el mediastino anterior. No se observan alteraciones en el esqueleto óseo torácico. Imagen quística renal derecha y de 12 mm.

Impresión diagnóstica:
Examen sin evidencias de tromboembolismo pulmonar. Opacidad nodular en el LID de naturaleza indeterminada.